Tomografía computada de tórax
Antecedentes clínicos: CA vesicular. Control.
Hallazgos: Tráquea y bronquios permeables. No se observan focos de condensación ni nódulos sospechosos. Superficies pleurales normales, sin derrame. Corazón y grandes vasos sin cambios. No se observan adenopatías hiliares y mediastino. Estructura ósea sin lesiones.
Impresión: Examen sin hallazgos sugerentes de diseminación secundaria en el tórax.